TC de tórax

Hallazgos:
Medidas de la aorta: Segmento Medida (mm) Anillo valvular aórtico 24 x 23 Porción sinusal 39 x 33 x 37 Unión sino-tubular 31 x 30 Aorta ascendente 37 x 35 Arco aórtico transverso 29 x 29 Istmo 28 x 33 Aorta descendente 44 x 46 Aorta infradiafragmática 32 x 33 Aorta a la altura del tronco celíaco 35 x 37 Aorta a la altura de las arterias renales 22 x 23 Aorta infrarrenal 37 x 39 Tronco de la arteria pulmonar de 27 mm de diámetro. Corazón de tamaño normal. Linfonodos mediastínicos de tamaño normal. Superficies pleurales y pericardio sin alteraciones. Árbol traqueo-bronquial principal permeable. Atelectasia subsegmentaria basal izquierda. No se observa imágenes de condensación ni nódulos mayores a 4mm. Enfermedad ateromatosa difusa. Disección de la aorta torácica descendente de aproximadamente 157mm de largo. Hematoma intramural en la pared medial de la aorta torácica descendente de 19mm de diámetro. Dilatación aneurismática de la aorta abdominal infrarrenal de hasta 39mm de diámetro mayor, 89mm de largo, que se extiende hacia ambas arterias iliacas comunes, con un cuello de 22mm de diámetro y 15mm de largo desde la arteria renal izquierda. Estenosis de aproximadamente un 50 % en el origen del tronco celiaco. Aorta abdominal, arterias iliacas comunes, iliacas internas e iliacas externas, mesentérica superior, mesentérica inferior permeables. Arterias renales permeables, con estenosis mayor a un 50% en el origen de la arteria renal derecha accesoria. Eje porto-espleno-mesentérico y venas hepáticas permeables. Vena cava inferior y venas iliacas comunes, iliacas internas e iliacas externas permeables, de calibre y trayecto normales. Hígado de forma, tamaño y densidad normales, sin lesiones focales. Vía biliar de calibre normal. Vesícula biliar distendida, de pared fina, con contenido homogéneo. Páncreas, bazo, riñones y suprarrenales de forma y tamaño normales. quistes renales bilaterales de hasta 177 uno de ellos a derecha con contenido denso. No se observa nefrolitiasis ni hidronefrosis. Vejiga distendida, de pared fina, con contenido homogéneo. Próstata de tamaño normal. Estómago no distendido. Intestino delgado, colon y apéndice cecal (retrocecal ascendente) de calibre normal. No se observa líquido libre peritoneal ni linfonodos retroperitoneales mayores a 10 mm.

Impresión diagnóstica:
Disección aórtica Stanford B. Hematoma intramural en la pared medial de la aorta torácica descendente. Dilatación aneurismática de la aorta ascendente y de la aorta abdominal infrarrenal. Estenosis de aproximadamente un 50% en el origen del tronco celiaco. Estenosis mayor a un 50% en el origen de la arteria renal derecha accesoria. Quistes renales bilaterales. Enfermedad ateromatosa difusa. Atelectasia subsegmentaria basal izquierda.